INFORME DE TC DE TÓRAX
HALLAZGOS: Árbol traqueo-bronquial principal permeable. Algunas secreciones en el lumen de la tráquea y bronquio fuente derecho. Leve engrosamiento de paredes bronquiales. Pulmones sin imágenes de condensación. Pequeños nódulos calcificados bilaterales, benignos. No se observa nódulos mayores de 5 mm. Superficie pericárdica sin alteraciones. Corazón de tamaño normal. Grandes vasos mediastínicos de trayecto y calibre normales. Tronco de la arteria pulmonar mide 22mm. Ateromatosis cálcica en vasos supraaórticos, aorta y arterias coronaria. No se identifica derrame pleural. No se observa linfonodos mediastínicos aumentados de tamaño. Esqueleto torácico sin lesiones.
IMPRESIÓN DIAGNÓSTICA: Sin evidencias de diseminación secundaria. Ateromatosis aortocoronaria.